Informe de TC de tórax
Hallazgos: Árbol tráqueo-bronquial principal permeable. Divertículo traqueal posterior derecho, de 16 mm. Engrosamiento bronquial derecho, mayor en el lóbulo inferior. Bronquiectasias cilíndricas en el lóbulo inferior derecho, algunas de ellas presentan imágenes de impactación mucosa. También se observa alguna bronquiectasias de menor calibre en el lóbulo superior derecho. No se observa focos de condensación. Escaso enfisema pulmonar. Nódulos pulmonares bilaterales de hasta 4 mm. Pequeñas opacidades nodulares con morfología árbol en brote el lóbulo superior derecho. Disminución de volumen y atelectasias retráctiles en el segmento apical del lóbulo superior derecho, de aspecto secuelar. Superficies pericárdicas sin alteraciones. Corazón de tamaño normal. Ateromatosis cálcica de arterias coronarias. Aorta elongada, con calcificaciones cálcicas de vasos supraaórticos. Arteria aorta descendente mide 31 mm. Dilatación de la raiz aórtica. Tronco de la arteria pulmonar de calibre normal mide 26 mm. No se identifica linfonodos mediastínicos aumentados de tamaño. Esqueleto torácico sin lesiones traumáticas ni infiltrativas evidenes. Espondilosis multisegmentaria.
Impresión diagnóstica: Signos inflamatorios bronquiales. Bronquiectasias en el lóbulo superior e inferior derecho, según lo descrito. Ateromatosis coronaria, vasos supraaórticos y aórticos. Dilatación de la raiz aórtica.